Informe de TC de tórax

Hallazgos:
Árbol traqueo-bronquial principal permeable. Leve engrosamiento difuso de las paredes bronquiales. Pulmones sin imágenes de condensación ni nódulos sospechosos. Atelectasia parcial del segmento medial del lóbulo medio. Banda atelectásica basal izquierda. Superficies pleurales y pericardio sin alteraciones. Corazón de tamaño normal. Grandes vasos mediastínicos de trayecto y calibre normales. Tenues placas ateromatosas calcificadas aórticas. No se observa linfonodos mediastínicos aumentados de tamaño. Esqueleto torácico sin lesiones. Tiroides pequeña, con nódulos hipodensos bilaterales.

Impresión diagnóstica:
Atelectasia parcial del lóbulo medio. Leve ateromatosis aórtica.